TOMOGRAFÍA COMPUTADA DE TÓRAX

HALLAZGOS:
Arbol tráqueo bronquial principal permeable. Muy escasas imágenes de enfisema centro lobulillar. No se observa nódulos mayores de 3 mm. de diámetro. La aorta y la arteria pulmonar se observan de trayecto y calibre normales. Placas calcificadas en las paredes aórticas. No se observa linfonodos mediastínicos mayores de 10 mm. en el eje menor. Cámaras cardíacas de tamaño normal.

IMPRESIÓN DIAGNÓSTICA:
Escaso enfisema pulmonar. Ateromatosis cálcica aórtica.